TC de tórax
Hallazgos: Árbol traqueo-bronquial principal permeable. No han aparecido focos de condensación ni nódulos sospechosos. Resolución completa de las opacidades en vidrio esmerilado visibles en estudio previo. Ha aparecido una tenue opacidad en vidrio esmerilado peribroncovascular apical del lóbulo superior derecho. Superficies pleurales y pericardio sin alteraciones. Corazón de tamaño normal. Grandes vasos mediastínicos de trayecto y calibre normal. No se observa linfonodos mediastínicos aumentados de tamaño. Hernia hiatal por deslizamiento. Tiroides prominente. No se observa lesiones óseas de aspecto agresivo.
Impresión: Sin evidencia de diseminación torácica. Resolución completa de las opacidades en vidrio esmerilado visibles en estudio previo y aparición de una nueva apical derecha, aspecto inflamatorio-infeccioso. Hernia hiatal.